Informe de TC de tórax
Hallazgos: Se logra adecuado contraste a nivel de arteria pulmonar y sus ramas segmentarias. Se identifican defectos de llene endoluminales, compatibles con trombos, a nivel del tronco de ambas arterias pulmonares, con extensión a ramas subsegmentarias. Arteria pulmonar de calibre normal, mide hasta 26 mm de diámetro máximo. La relación ventrículo derecho - ventrículo izquierdo es igual a 1 y no se observa desviación del tabique interventricular hacia la izquierda. Aorta toráxica, troncos arteriales supra aorticos y arteria pulmonar de calibre normales y permeables. Corazón de tamaño normal, sin derrame pericardico. Árbol tráqueo-bronquial principal de calibre normal y permeable. Bandas atelectásicas subsegmentarias basales bilaterales. Derrame pleural bilateral. No se observa neumotórax. No se observa linfonodos mediastínicos mayores a 10 mm. Incidentalmente se observa engrosamiento nodular del peritoneo. Ascitis moderada. Lesion focal hipodensa hepatica en lobulo derecho, mide 20mm.
Impresión: Tromboembolismo pulmonar que compromete el tronco de ambas arterias pulmonares, con extensión a ramas segmentarias, sin signos de sobrecarga ventricular ni hipertensión pulmonar. Bandas atelectásicas subsegmentarias basales bilaterales. Derrame pleural bilateral. Engrosamiento omental con ascitis moderada, que puede estar en contexto de carcinomatosis. Correlacionar con antecedentes y de estimarse necesario clínicamente TC de abdomen pelvis con contraste. Lesion focal hipodensa hepatica en lobulo derecho, mide 20mm.